TC de tórax
Hallazgos: Árbol tráqueo-bronquial principal permeable. Discreta diltacion del tronco de la arteria pulmonar (3,1 cm). Defecto de llene en vena cava superior compatible con trombo. Linfonodos mediastínicos discretamente aumentados de tamaño (paratraqueales y paraaorticos). Pulmones bien insuflados, con bandas atelectásicas en ambos lobulos inferiores, lobulo medio y lingula. Nódulo de 5mm en segmento superior de lóbulo inferior derecho y dos nódulos subpleurales en segmento basal lateral de lóbulo inferior izquierdo. No se observa derrame pleural. Camaras cardiacas de tamaño normal. Derrame pericardico leve. Corazón de tamaño normal.
Impresión: Bandas atelectásicas bibasales Dilatacion del tronco de la arteria pulmonar, posiblemente por hipertensión pulmonar. Trombo en vena cava superior. Nódulos pulmonares de naturaleza indeterminada. Derrame pericardico.